Descripción de hallazgos:
Vía aérea principal permeable con leve engrosamiento parietal difuso. Opacidades en vidrio esmerilado y patrón reticular de distribución en parche, asociadas a bronquiolectasias y bronquiectasias por tracción, bilaterales, de predominio en tercio medio y región central, que impresiona de leve mayor cuantía que en examen previo, principalmente por leve mayor desarrollo de bronquiectasias de tracción. Signos de atrapamiento aéreo bilateral leve, mayor a izquierda, de predominio en el lóbulo inferior. Bula subpleural en segmento posterior del lóbulo inferior derecho, sin cambios. Nódulo pulmonar en segmento lateral del lóbulo medio ha aumentado de tamaño de 6 a 8 mm (imagen 58). Resto de los nódulos descritos anteriormente no presentan cambios significativos. Leve derrame pleural bilateral. Corazón de tamaño normal. Pericardio sin alteraciones. Calcificaciones del anillo mitral. Grandes vasos mediastínicos de calibre y trayecto normal. Placas de ateroma calcificadas en aorta, troncos supraaórticos y arterias coronarias. Linfonodos mediastínicos paratraqueales inferiores bilaterales, prevasculares, subaórticos y paracardíacos derechos aumentados de tamaño hasta 14 mm a nivel paratraqueal inferior derecho, de mayor tamaño que en estudio previo. Signos de mastectomía izquierda. Columna vertebral con lesiones degenerativas. Esqueleto torácico sin lesiones infiltrativas evidentes. Hernia de la pared abdominal en línea media supraumbilical.

Impresión diagnóstica:
Enfermedad pulmonar difusa con fibrosis y signos de bronquiolitis constrictiva, con discreta progresión de la fibrosis respecto a estudio previo. Leve derrame pleural bilateral. Aumento de tamaño de nódulo del lóbulo medio y de las adenopatías mediastínicas. Ateromatosis de aorta, troncos supraaórticos y arterias coronarias.